TC de tórax
Antecedentes: Obs Enfermedad linfoproliferativa.
Hallazgos: Traquea y bronquios permeables, de calibre normal. Parénquima pulmonar sin focos de condensación. Pequeño nódulo de 5 mm en el lóbulo inferior izquierdo (imagen 98). Escasos focos de aumento de atenuación en vidrio esmerilado en lóbulos superiores, inespecífico. Engrosamiento pleural focal en el LSI adyacente a la segunda costilla y más lineal de hasta 6 mm en relación al LSD adyacente a la cuarta costilla. Grandes vasos del mediastino de trayecto calibre normal. Placas de calcio en la pared aórtica. Corazón de tamaño normal. Adenopatías hiliares y mediastínicas en todos los compartimentos, con un conglomerado de mayor tamaño paraesofágico de 26 mm. Adenopatías cervicales inferiores, supraclaviculares y axilares de cada 26 mm de diámetro mayor. No se identifican lesiones óseas.
Impresión diagnóstica: Adenopatías hiliares, mediastínicas y parietales, compatibles con una enfermedad linfoproliferativa. Pequeño nódulo pulmonar izquierdo de naturaleza indeterminada.